Hallazgos: Vía aérea principal permeable. Leve engrosamiento difuso de las paredes bronquiales y discreta dilatación bronquial cilíndrica bibasal. Enfisema pulmonar paraseptal sustancial y centrolobulillar bilateral. No se observa focos de condensación. Nódulo pulmonar sólido con calcificación central de 10 mm en el segmento superior del lóbulo inferior derecho, retrae discretamente la pleura y los bronquiolos adyacentes, de aspecto no agresivo. Nódulo de 4 mm en el segmento basal lateral del lóbulo inferior izquierdo (imagen 190). Ambos nódulos no han variado respecto a examen de 2017. Muy tenue vidrio esmerilado periférico en los segmentos basales del lóbulo inferior izquierdo. Mínimo retículo subpleural basal lateral derecho. No se observa derrame pleural. Hernia diafragmática posterior derecha con contenido adiposo, sin signos de complicación. Dilatación de la arteria pulmonar, mide 31 mm. Aorta permeable y de calibre normal, con algunas placas de ateroma parcialmente calcificadas parietales. No se observan adenopatías, algunos linfonodos mediastínicos derechos calcificados. Corazón de tamaño normal, no se observa derrame pericárdico. Sin lesiones óseas de carácter agresivo.
Impresión: Tenue vidrio esmerilado basal izquierdo, que pudiera ser de origen inflamatorio. Pequeño nódulo pulmonar basal izquierdo, indeterminado, sin cambios. Enfisema pulmonar. Algunas bronquiectasias bibasales. Dilatación de la arteria pulmonar. Ateromatosis aórtica.